TC DE TÓRAX
HALLAZGOS: Reservorio de quimioterapia ubicado en región pectoral izquierda con extremo distal en vena cava superior. Árbol traqueo-bronquial principal permeable. No se observa imágenes de condensación. Nódulo sólido periférico lingular de 7 mm (imagen 77), nódulo sólido en el segmento basal posterior del lóbulo inferior derecho de 4 mm (imagen 257) y pequeño nódulo en segmento apical del lóbulo superior derecho de 3 mm (imagen 121). Quiste aéreo pared fina en el lóbulo superior izquierdo de 12 mm, inespecífico. Superficies pleurales y pericardio sin alteraciones. Corazón de tamaño normal. Grandes vasos mediastínicos de trayecto y calibre normales. Adenopatías paraesofágicas de hasta 18 mm. Esqueleto torácico sin lesiones. Nódulo ovalado con densidad de tejido adiposo a nivel del plano facial muscular dorsal derecho, de aproximadamente 43 x 8 mm medida en el plano axial.
IMPRESIÓN: Adenopatías paraesofágicas. Nódulos pulmonares bilaterales de naturaleza indeterminada. Lesión de estirpe lipomatosa dorsal derecha, posiblemente lipoma.